DESCRIPCIÓN DE HALLAZGOS: Tráquea y bronquios principales permeables. En el parénquima pulmonar no observo nódulo ni masas. Banda atelectásica del lóbulo inferior izquierdo. No observo signos de enfermedad pulmonar intersticial. Aorta y arteria pulmonar de calibre normal, sin defectos de llene. Corazón de tamaño normal, no hay alteraciones pericárdicas. No observo adenopatías mediastínicas. Esófago torácico de características normales.
IMPRESIÓN: Pequeña atelectasia plana basal izquierda. Resto sin hallazgos de significado patológico.